Hallazgos: Artefacto de movimiento respiratorio y cardíaco, que degrada la calidad de la imagen. Adecuado contraste arteria pulmonar y ramas principales. No se observa defectos de llene sugerentes de trombos en las ramas principales. Tronco de la arteria pulmonar de calibre normal, mide 26 mm. Corazón aumentado de tamaño, con crecimiento de las cámaras derechas, con relación VD/VI mayor de 1. Leve cantidad de líquido pericárdico. No se observa trombos intracavitarios. Dilatación de la vena cava inferior y de las venas suprahepáticas, con reflujo de contraste hacia de ellas. Aorta torácica de calibre normal, con extensas placas de ateroma parietales y en troncos supraaórticos. Linfonodos mediastínicos de hasta 11 mm a nivel subaórtico. Vía aérea principal permeable. Irregularidad de la pared de la tráquea y bronquios principales, con leve disminución de calibre del origen del bronquio fuente derecho. Ocupación por contenido hipodenso de los bronquios para los segmentos basal posterior y basal lateral del lóbulo inferior izquierdo. Extenso enfisema pulmonar de predominio centrolobulillar. Focos de condensación que comprometen casi la totalidad de los lóbulos inferiores, especialmente el derecho, de densidad heterogénea y, en menor medida en los segmentos posteriores de los lóbulos superiores y lateral del lóbulo medio. Derrame pleural laminar bilateral. Calcificaciones pleurales bilaterales, mayores a derecha. Engrosamiento pleural nodular en la cisura menor a izquierda de hasta 28 mm. Tiroides aumentada de tamaño a expensas de lóbulo derecho, heterogénea. Marcapasos en región pectoral izquierda con electrodo con extremo en VD. Catéter yugular derecho con extremo distal en vena cava superior. Sonda enteral avanzada a abdomen.
Impresión: Sin evidencias de tromboembolismo pulmonar. Cardiomegalia y signos de insuficiencia cardíaca derecha. Leve derrame pericárdico. Extensos focos de condensación lobares inferiores. Enfisema pulmonar. Derrame pleural laminar bilateral. Engrosamiento pleural nodular izquierdo y placas pleurales calcificadas bilaterales. Adenopatía subaórtica.